Descripción de hallazgos:
Vía aérea central permeable. No se observan imágenes de condensación. Atelectasias subsegmentarias en lóbulos inferiores. Algunos nódulos pulmonares bilaterales de hasta 6 mm, tres opacidades nodulares en vidrio esmerilado, en el segmento apical del lóbulo superior izquierdo (imagen 91) y en segmento lingular inferior (imagen 181 y 206). No se observa derrame pleural ni neumotórax. Grandes vasos mediastínicos de calibre conservados, con placa de ateroma parietales parcialmente calcificadas aórticas. Corazón de tamaño normal. Calcificaciones en arterias coronarias. Linfonodos mediastínicos de tamaño normal.

Impresión diagnóstica:
Pequeños nódulos pulmonares bilaterales de naturaleza indeterminada. Ateromatosis cálcica aórtica y de arterias coronarias.